Hallazgos: Examen técnicamente adecuado con buena opacificación de la arteria pulmonar y sus ramas. No se observa defectos de llene en el árbol arterial pulmonar compatibles con trombos. Tronco de la arteria pulmonar de 23 mm de diámetro. Cámaras cardíacas de tamaño conservado, con relación VD/VI menor a 1. Resto de grandes vasos mediastínicos sin alteraciones. No se observa linfonodos aumentados de tamaño. Superficies pleurales y pericardio sin alteraciones. Árbol tráqueo-bronquial principal permeable. Atelectasias segmentarias basales posteriores. No se identifica foco de condensación ni nódulos pulmonares mayores de 4 mm. Esqueleto torácico sin lesiones infiltrativas. Hígado con disminución de su densidad en forma difusa. Gastrectomía en manga resectiva, con líquido denso perihepático, gastro-esplénico y gastro-duodenal de leve cuantía, sin signos de sangrado activo en estas fases. Mínimo neumoperitoneo y enfisema subcutáneo, probablemente post quirúrurgico.
Impresión: Examen sin evidencias de tromboembolismo pulmonar. Atelectasias segmentarias posteriores. Hemoperitoneo leve y neumoperitoneo, probablemente postquirúrgico, sin evidencias de sangrado activo en este estudio. Esteatosis hepática difusa.